TOMOGRAFÍA COMPUTADA DE TÓRAX

HALLAZGOS:
Tráquea y bronquios principales permeables. Nódulo sólido de contornos lisos de 7 mm en el segmento anterior del lóbulo superior izquierdo (imagen 122). No ha variado con respecto a examen previo. No se identifican otros nódulos pulmonares. Contornos pleurales y pericardio sin alteraciones. Grandes vasos mediastínicos permeables. Dilatación aneurismática de la totalidad de la aorta ascendente con un diámetro de hasta 45 mm. El diámetro del tronco de la arteria pulmonar es normal. No se observan lesiones óseas traumáticas ni destructivas.

IMPRESIÓN:
Nódulo sólido del lóbulo superior izquierdo, estable en tamaño. Aneurisma de la aorta ascendente.